TC de tórax

Descripción de hallazgos:
Arbol tráqueo bronquial principal permeable. No hay foco de condensación ni elementos de enfermedad pulmonar difusa. Pequeño nódulo subpleural en segmento ápico posterior que mide 2 mm. Superficies pleurales y pericárdicas sin alteraciones. No hay derrame pleural. Corazón de tamaño normal. Grandes vasos mediastínicos son de tamaño y calibre normal. Aorta ascendente mide 32 mm., descendente 22 y tronco de la arteria pulmonar mide 29 mm. Placa ateromatosa cálcica en troncos supraaórticos. No se observa linfonodos mediastínicos aumentados de tamaño. No se observan lesiones óseas destructivas evidentes (falta reconstrucción sagital). A nivel de dos tercios distales de esófago se observa dilatado con contenido alimentario en su interior, estos hallazgos compatibles con trastorno de su motor de su patología de base.

Impresión:
Tomografía sin evidencias de enfermedad pulmonar difusa. Ateromatosis aórtica. Dilatación esofágica en relación a trastorno motor de su patología de base y un nódulo en lóbulo superior izquierdo de aspecto indeterminado.